Hallazgos:
Se cuenta con una TC de tórax del 24/12/2019 para comparar. En el presente control se aprecia una evolución favorable de los nódulos y condensaciones cavitadas, bilaterales, actualmente sólo evidenciando imágenes quísticas residuales de paredes finas en el lóbulo superior derecho (imágenes 80 y 146) y una condensación periférica, subpleural, en el segmento anterior del lóbulo inferior izquierdo (imagen 137), que probablemente sean residuales. Fina atelectasia lineal basal derecha. Superficies pleurales sin alteraciones, sin derrame. Corazón de tamaño normal. No se identifica derrame pericárdico. Grandes vasos mediastinicos de calibre y trayecto conservados. No se observa adenopatías mediastínicas, cervicales, axilares ni en los segmentos retroperitoneales visibles. En los cortes de abdomen no impresionan hallazgos de significado relevante. Esqueleto torácico visible sin lesiones destructivas.

Impresión diagnóstica:
Evolución favorable de los nódulos y condensaciones cavitadas bilaterales, los cuales podrían estar en contexto de vasculitis.